TC DE TÓRAX
DESCRIPCIÓN DE HALLAZGOS: Se obtiene contraste adecuado de la arteria pulmonar y sus ramas. El examen se vio algo limitado por artefactos de movimiento (paciente no mantiene apnea inspiratoria). Dilatación del tronco de la arteria pulmonar que alcanza 3,3 cm de diámetro. También se observa dilatación de ramas arteriales intrapulmonares. Defecto de llene excéntrico en rama del segmento basal ántero-medial del lóbulo inferior izquierdo. Los pulmones presentan un patrón de atenuación en mosaico con áreas parcheadas de vidrio esmerilado. En las zonas de mayor densidad se observan vasos de mayor calibre. Importante dilatación de arterias bronquiales. Cámaras cardiacas aumentadas de tamaño con relación ventrículo derecho-ventrículo izquierdo mayor a uno. Aumento de grosor de las paredes del ventrículo derecho. Abundantes placas calcificadas en las paredes aórticas.
IMPRESIÓN: Los hallazgos descritos son compatibles con hipertensión pulmonar secundaria a TEP crónico. Sobrecarga ventricular derecha.